TOMOGRAFÍA COMPUTADA DE TÓRAX
HALLAZGOS: Examen técnicamente adecuado, con buena opacificación de la arteria pulmonar y sus ramas. No se observan defectos de llene en el árbol arterial pulmonar compatibles con trombos. Tronco de la arteria pulmonar de 22 mm de diámetro. Cámaras cardiacas de tamaño conservado, con relación VD/VI < 1. Grandes vasos mediastínicos sin alteraciones. Algunas calcificaciones ateromatosas aórticas y troncos supraaórticos. Leve aumento de tamaño de linfonodos mediastínicos de hasta 14 mm en el eje corto. Mínimo derrame pleural izquierdo. No se identifica derrame a derecha ni derrame pericárdico. Árbol traqueo-bronquial principal permeable. Con escasas secreciones en tráquea cervical baja. Pulmones adecuadamente insuflados, múltiples opacidades en vidrio esmerilado de predominio basal, además de focos de relleno alveolar bibasales mayores a derecha. Opacidad nodular basal periférica derecha, de predominio en segmento lateral del Lóbulo inferior, que realza con medio de contraste. Esqueleto torácico sin lesiones.
IMPRESIÓN DIAGNÓSTICA: Examen sin evidencias de tromboembolismo pulmonar. Opacidades en vidrio esmerilado y focos de relleno alveolar bibasales, mayores derecha de probable origen inflamatorio infeccioso, asociado a adenopatías de aspecto reactivas. La opacidad nodular del lóbulo inferior derecho es posiblemente inflamatoria, sin embargo se sugiere controlar. Mínimo derrame pleural izquierdo